TC de tórax
Descripción de hallazgos: Aorta torácica de calibre y trayecto conservados en todos sus segmentos. Mide aproximadamente 23 mm en anillo, 29mm en seno coronario, 25mm en unión sino tubular, 33 mm en aorta ascendente proximal, 30 mm en arco y 28 mm en aorta descendente. Placas ateromatosas calcificadas en arco de la aorta y porción descendente. Se identifica una arteria bronquial levemente dilatada, que mide aproximadamente 2,5 mm, con origen en aorta descendente. Vasos supraaórticos de calibre conservado. Trayecto tortuoso de arterias carótidas comunes y de arterias vertebrales. En particular la arteria subclavia izquierda se observa de trayecto y calibre normales, sin presencia de estenosis, dilataciones aneurismáticas ni signos sugerentes de la presencia de fístulas. Hipodensidad en el trayecto de la vena axilar izquierda, en todas las fases del examen compatible con la trombosis venosa crónica. Resto de grandes vasos mediastínicos de calibre conservado. Tronco de la arteria pulmonar mide 20 mm. No se identifican defectos de llenes compatible con trombos en ramas principales ni segmentarios de la arteria pulmonar. Corazón aumentado de tamaño. Calcificaciones en plano valvular aórtico. Pequeño linfonodo en espacio prevascular de 7 mm, inespecífico. Restantes linfonodos mediastínicos de tamaño normal. Pericardio sin alteraciones. No se observa derrame pleural significativo. Árbol traqueo-bronquial principal permeable. Engrosamiento bronquial difuso. No se observan imágenes de condensación ni nódulos pulmonares mayores de 5 mm. Engrosamientos pleuroparenquimatosos apicales y bibasales, de aspecto residual. Bandas atelectásicas en bases pulmonares. Esqueleto torácico sin lesiones. Elementos de osteosíntesis en húmero izquierdo. Marcapasos en región pectoral izquierda, con electrodos continuos. Uno de los electrodos con loop en la aurícula derecha y extremo distal en vena cava superior. El otro electrodo en VD. Leve enfisema subcutáneo de las partes blandas de la pared torácica adyacentes al sitio del implante. En segmentos visibles del abdomen se observan quistes renales simples izquierdos de hasta 21 mm.
Impresión: Hallazgos compatibles con trombosis de vena axilar izquierda. Cardiomegalia. Electrodos marcapasos en vena cava superior y VD. Ateromatosis aórtica. Leve enfisema de la pared torácica.